TC de tórax
Hallazgos: Vía aérea central permeable. Bronquiectasias cilíndricas bilaterales, mayor en los lóbulos inferiores, con fenómenos de impactación mucosa de la vía aérea. No se observan focos de condensación. No se observa derrame pleural. Grandes vasos de trayecto normal. La aorta ascendente mide 37 mm y la aorta descendente 26 mm. El tronco de la arteria pulmonar principal mide 30 mm. Corazón de tamaño normal. Linfonodos hiliares y mediastínicos normales.
Impresión diagnóstica: Bronquiectasias cilindricas bilaterales.